Tomografía computada de tórax
Descripción de hallazgos: Tráquea y bronquios principales permeables. No se observan focos de condensación pulmonares ni nódulos sospechosos. Superficies pleurales sin alteraciones. Corazón de tamaño normal. Pericardio fino. Grandes vasos mediastínicos de trayecto y calibre normal. No se observan linfonodos aumentados de tamaño. Esqueleto tóracico sin lesiones traumáticas ni destructivas.
Impresión diagnóstica: Estudio sin hallazgos patológicos.